TC de tórax
Hallazgos: Examen limitado por presencia de artefactos que degradan la calidad de la imagen. Regular opacificación de la arteria pulmonar y sus ramas principales, en estas condiciones, no se observan defectos de llene en el árbol arterial pulmonar compatibles con trombos, sin adecuada evaluación hacia distal. Grandes vasos mediastínicos sin alteraciones. Tronco de la arteria pulmonar de 28 mm de diámetro. Cámaras cardiacas de tamaño conservado, con relación VD/VI < 1. Árbol traqueo-bronquial principal permeable. Persisten focos de condensación parcheados, peribroncovasculares, de distribución difusa bilateral, con considerable disminución de las áreas en vidrio esmerilado. Ha aparecido extensa atelectasia del lobulo inferiro izquierdo. No se observa linfonodos mediastínicos mayores de 10 mm. Esqueleto torácico sin lesiones traumáticas ni infiltrativas evidentes. Tubo endotraqueal con extremo distal a 37 mm de la carina. Sonda enteral con extremo distal en estómago.
Impresión: Examen limitado, sin evidencias de tromboembolismo pulmonar en los segmentos evaluables. Focos de condensación asociado a vidrio esmerilado bilateral, en contexto de cuadro infeccioso en evolución. Atelectasia del lobulo inferior izquierdo.